Informe de TC de tórax
Hallazgos: Árbol traqueo-bronquial principal permeable. Pulmones adecuadamente insuflados, no se observa imágenes de condensación. Los nódulos que se controlan permanecen estables en número, sin embargo, varios del LII han aumentado de tamaño, por ejemplo, el nódulo del segmento basal anteromedial del lóbulo inferior izquierdo aumentó de 8 a 11 mm (imagen 201) y un nódulo del segmento basal posterior del lóbulo inferior izquierdo aumentó de 7 a 9 mm (imagen 225). Cambios post actínicos en lóbulos superiores y segmento superior del lóbulo inferior derecho. Superficies pleurales y pericardio sin alteraciones. Corazón de tamaño normal. Grandes vasos mediastínicos de trayecto y calibre normales. Ateromatosis aorticas y coronaria. No se observa linfonodos mediastínicos aumentados de tamaño. Esqueleto torácico sin lesiones. Espondilosis dorsal.
Impresión: Nódulos pulmonares bilaterales compatibles con implantes secundarios, que en el lóbulo inferior izquierdo han aumentado de tamaño. Ateromatosis aortocoronaria.